Tomografía computada de tórax
Hallazgos: Persiste la masa de la región hiliar izquierda, que no presenta cambios significativos en su tamaño al comparar con examen previo. Esta lesión ocluye totalmente el bronquio para el lóbulo superior, el cual se encuentra atelectásico y adosado a la pleura mediastínica. Adenopatía mediastínica paraaórtica de 1.9 cm. de diámetro que ha disminuido de tamaño, antes medía 2.2 cm. Persisten también los signos de invasión de la arteria pulmonar izquierda y de la vena pulmonar superior. Derrame pleural izquierdo de leve a moderada cuantía con engrosamiento pleural sin evidencias de nódulos en este estudio. Los nódulos pulmonares derechos no presentan variaciones en su morfología ni tamaño. Corazón de tamaño normal.
Impresión diagnóstica: Control neoplasia pulmonar, sin cambios significativos al comparar con estudio previo. Adenopatía paraaórtica que ha disminuido de tamaño. Derrame pleural izquierdo sin variaciones. Pequeños nódulos pulmonares derechos sin cambios de tamaño.